Hallazgos: Fenómenos hipoventilatorios en ambos lóbulos inferiores. No se observa imágenes de condensación. Pequeño nódulo pulmonar de 3 mm en el segmento basal antero-medial del lóbulo inferior izquierdo. No hay derrame pleural ni neumotórax. Árbol traqueo bronquial principal de calibre normal y permeable. Grandes vasos mediastínicos de calibre normal, con calcificaciones parietales aórticas y de las arterias coronarias. Corazón de tamaño normal, sin derrame pericárdico. No se observan adenopatías axilares, hiliares ni mediastínicas.
Impresión diagnóstica: Pequeño nódulo pulmonar izquierdo, de naturaleza indeterminada. Ateromatosis aórtica y de las arterias coronarias.